Descripción de hallazgos: Árbol tráqueo-bronquial principal permeable. Grandes vasos mediastínicos de trayecto y calibre normal. Pulmones bien insuflados, sin imágenes de condensación ni nódulos mayores a 3 mm. Mínimo derrame pleural laminar izquierdo. No se observa linfonodos mediastínicos aumentados de tamaño. Corazón de tamaño normal. Sutura metálica a nivel del esófago distal en relación a esófago-entero anastomosis.
Impresión: Mínimo derrame pleural.